TC de tórax

Hallazgos:
Artefacto movimiento que limita parcialmente la evaluación de las bases pulmonares. Tráquea y bronquios principales permeables. No se identifican imágenes de condensación. Pequeños nódulos pulmonares de 2 mm en segmento anterior del lóbulo superior derecho (imagen 80), de 3 mm en segmento superior de lóbulo inferior derecho (imagen 116) y de 6 mm en segmento basal posterior del lóbulo inferior izquierdo (imagen 247). Algunas opacidades nodulares pericisurales y de morfología poligonal con el aspecto de linfonodos y nódulos calcificados bilaterales benignos. Pericardio fino, sin derrame. No se observa derrame pleural. Corazón aumentado de tamaño, con signos de crecimiento de cavidades izquierdas. Calcificaciones en vasos coronarios. Aorta torácica ascendente dilatada, mide hasta 46 mm. Placas ateromatosas calcificadas aórticas y en tronco vasculares supraaórticos. Dilatación del tronco arteria pulmonar, que mide 40 mm. No identifico adenopatías mediastínicas ni axilares. Esqueleto torácico sin lesiones de aspecto agresivo evidentes. Signos de fractura antigua del esternón y del cuarto arco costal derecho. Duplicación de arcos costales izquierdos. Signos tomográficos de anemia, con menor densidad del pool vascular respecto al miocardio.

Impresión diagnóstica:
Pequeños nódulos pulmonares indeterminados. Cardiomegalia, con dilatación de cavidades izquierdas. Ateromatosis aortocoronaria y de vasos supraaórticos, con dilatación de la aorta ascendente. Dilatación del tronco de la arteria pulmonar.